TC de tórax

Descripción de hallazgos:
Árbol tráqueo-bronquial principal permeable. Bronquiectasias cilíndricas, asociado a disminución e volumen de ambos lóbulos superiores. Grandes vasos mediastínicos de trayecto y calibre normal. Pulmones bien insuflados, sin imágenes de condensación. En la periferia de ambos pulmones, de predominio basal se identifica finas densidades reticulares, asociado a imágenes de panalización en ambas bases y bronquiolectasias por tracción. Se observan algunas áreas de vidrio esmerilado, asociado a nódulos centrolobulillares, con aspecto de árbol en brote. No se observa derrame pleural. No se observa linfonodos mediastínicos aumentados de tamaño. Corazón de tamaño normal.

Impresión:
Enfermedad pulmonar intersticial difusa con elementos de fibrosis en las regiones basales. Áreas de vidrio esmerilado y nódulos centrolobulillares, que podría estar en el contexto de impactacion mucosa de la vía aérea distal o patología infecciosa. Atelectasia cicatricial de ambos lóbulos superiores, asociado a bronquiectasias cilíndricas.